Descripción de hallazgos: Vía aérea central permeable. No se observa focos de condensación ni nódulos sospechosos. Mínimo enfisema paraseptal apical derecho. Superficies pleurales sin alteraciones. Corazón de tamaño normal. Pericardio fino. Grandes vasos mediastínicos de calibre normal. No se observa adenopatías mediastínicas ni axilares. Tampoco hay evidencia lesiones óseas infiltrativas. Disminución de la densidad hepática forma difusa. Nódulo suprarrenal izquierdo de 15 mm y -12 UH.
Impresión: Mínimo enfisema paraseptal. Esteatosis hepática difusa. Adenoma suprarrenal izquierdo.